Tomografía computada de tórax
Descripción de hallazgos: Árbol traqueo-bronquial principal permeable, con calcificaciones de cartílagos traqueo bronquiales. Pulmones poco insuflados. No se observa imágenes de condensación ni nódulos pulmonares sospechosos. Condensación - atelectasia segmentaria basal derecha y subsegmentarias basales izquierdas. No se observa derrame pleural ni pericárdico. Corazón de tamaño normal. Ateromatosis coronaria. Cambios quirúrgicos de revascularización miocárdica. Dispositivo marcapaso ubicado región pectoral izquierda, con extremos distales de electrodos en orejuela derecha y pared lateral apical del VD. Grandes vasos mediastínicos de calibre conservado. Extensas calcificaciones en aorta ascendente, arco aórtico, aorta descendente y origen de la subclavia izquierda. No observo adenopatías mediastínicas, hiliares ni axilares. Esqueleto torácico sin lesiones de aspecto agresivo. Cambios post quirúrgicos de esternotomía. Secuelas de fracturas costales anteriores derechas y acuñamiento del cuerpo vertebral T12, con leve pérdida del alineamiento del muro posterior vertebral. Placa y tornillos de osteosíntesis en húmero proximal derecho. Catéter de derivación subcutáneo anterolateral toracoabdominal derecho.
Impresión: Hallazgos imagenológicos no sugerentes de neumonía COVID 19. Condensación - atelectasia basal derecha. Ateromatosis aortocoronaria. Acuñamiento de T12.